Tomografía computada de tórax

Hallazgos:
Examen técnicamente adecuado, con buena opacificación de la arteria pulmonar y sus ramas. No se observan defectos de llene en el árbol arterial pulmonar compatibles con trombos. Tronco de la arteria pulmonar de 29 mm de diámetro. Cámaras cardiacas de tamaño conservado, con relación VD/VI < 1. Placas parietales calcificadas en vasos coronarios. Grandes vasos mediastínicos sin alteraciones. Ateromatosis mixta de la aorta y vasos supraaórticos. No se observan linfonodos mediastínicos aumentados de tamaño. Superficies pleurales y pericardio sin alteraciones. Engrosamiento pleural izquierdo asociado a gruesas calcificaciones densas. Árbol traqueo-bronquial principal permeable. Múltiples focos en vidrio esmerilado con algunas áreas de condensación, ubicados en todos los lóbulos pulmonares, de predominio periférico. Enfisema pulmonar paraseptal bilateral leve. Atelectasias basales subsegmentarias bilaterales. Cambios degenerativos de columna vertebral. Incidentalmente se identifica múltiples cálculos pequeños en vesícula.

Impresión diagnóstica:
Examen sin evidencias de tromboembolismo pulmonar. Hallazgos descritos en parénquima pulmonar son altamente sugerentes de neumonía por covid. Enfisema pulmonar. Engrosamiento pleural izquierdo con placas calcificadas que podría corresponder a secuela postinflamatoria. Colecistolitiasis. Ateromatosis aorto coronaria y de vasos supraaórticos